TOMOGRAFÍA COMPUTADA DE TÓRAX

HALLAZGOS:
Fibrosis pulmonar avanzada en el pulmón izquierdo. Significativa disminución de volumen, panalización y bronquiectasias por tracción. En el tronco de la arteria pulmonar izquierda se observa un trombo excentrico, con calcificaciones periféricas, crónico, que se extiende hacia las ramas del lóbulo inferior. Disminución significativa del calibre de las arterias para el lóbulo inferior izquierdo. Este trombo obstruye parcialmente la rama para las arterias del lóbulo superior izquierdo. Dilatación de arterias bronquiales para el pulmón izquierdo. Pulmón derecho transplantado, con disminución de volumen del lóbulo medio y del lóbulo inferior. Los vasos pulmonares derechos se observan de calibre conservado y el sitio de anastomosis de las arterias pulmonares es amplio. El drenaje venoso del lóbulo superior derecho y el lóbulo medio se realiza a través de vena pulmonar única visible con un ostium que mide 13 x 9 mm. de diámetro. No se observa claramente el drenaje venoso del lóbulo inferior derecho y se visualizan sólo pequeñas estructuras venosas centrales y ramas venosas de la pared que drenan a la vena ácigos El tronco de la arteria pulmonar principal mide 29 mm. Corazón con dilatación de cavidades derechas. Linfonodos mediastínicos de calibre normal.

IMPRESIÓN:
Fibrosis pulmonar. Trasplante pulmonar derecho. Tromboembolismo pulmonar crónico izquierdo. Signo de hipertensión pulmonar y sobrecarga de cavidades derechas. No se observa el drenaje venoso del lóbulo inferior derecho y el drenaje se realiza a través de colaterales en la pared torácica.